TOMOGRAFÍA COMPUTADA DE TÓRAX

DESCRIPCIÓN DE HALLAZGOS:
Traquea y bronquios principales permeables. No se observan focos de condenación ni nódulos en el parénquima pulmonar. Atelectasia pasiva en los lóbulos inferiores. Leve derrame pleural bilateral, de mayor cuantía a derecha. No se observa neumotórax. Vasos mediastínicos de calibre normal. No se observan adenopatías mediastínicas, hiliares ni parietales. Corazón de tamaño normal. No se observa derrame pericárdico.

IMPRESIÓN:
Leve derrame pleural bilateral.